Informe de TC de tórax

Hallazgos:
Artefacto de movimiento lo que disminuye la calidad del estudio. Moderado a severo derrame pleural bilateral, algo mayor a derecha, determinando atelectasia completa pasiva de ambos lóbulos inferiores, los cuales muestran impactaciones mucosas en su interior. Árbol traqueo bronquial principal permeable. Nódulo de 3 mm en el segmento apical del lóbulo superior derecho (imagen 85). Nódulo calcificado apical izquierdo (imagen 50), sin significado patológico. Corazón de tamaño aumentado. Pericardio sin alteraciones. Adenopatías paratraqueales derechas altas y bajas, de hasta 11 mm. Grandes vasos mediastínicos de trayecto y calibre conservado. Placas de ateromas cálcico en cayado aórtico. Catéter venoso yugular derecho con extremo distal en vena cava superior. Sonda enteral con extremo distal en cuerpo del estómago. Múltiples lesiones óseas osteoblásticas en el esqueleto óseo torácico axial, apendicular y en parrilla costal.

Impresión:
Moderado a severo derrame pleural bilateral, mayor a derecha. Nódulos pulmonares apicales derechos, de naturaleza indeterminada. Múltiples lesiones óseas compatibles con implantes secundarios. Cardiomegalia.